DESCRIPCIÓN DE HALLAZGOS: Árbol traqueo-bronquial principal permeable. Pulmones adecuadamente insuflados, sin imágenes de condensación. Nódulo sólido subpleural de 4 mm en el segmento posterior del lóbulo superior derecho (imagen 51). Opacidades reticulares periféricas posteriores de ambos lóbulos inferiores, pueden ser secundarias a hipoinsuflación. Superficies pleurales y pericardio sin alteraciones. Corazón de tamaño normal. Grandes vasos mediastínicos de trayecto y calibre normales. Aterosclerosis aórtica y coronaria. No se observan linfonodos mediastínicos aumentados de tamaño. Leves cambios degenerativos de columna dorsal.
IMPRESIÓN: Pequeño nódulo pulmonar derecho de naturaleza indeterminada.